Tomografía computada de tórax

Hallazgos:
Árbol traqueobronquial principal permeable. Enfisema centro acinar. Masa pulmonar paratraqueal e hiliar derecha de contornos irregulares, predominantemente hipodensa, que mide aproximadamente 84 x 65 x 99 mm en sus diámetros anteroposterior, transverso y longitudinal, respectivamente. Esta masa disminuye levemente el calibre del bronquio intermedio, sin obliterarlo e invade la vena cava superior con extensión distal hacia la orejuela y aurícula derecha y proximal hacia el inicio de los troncos braquiocefálicos. Vena yugular interna izquierda de calibre disminuido, posiblemente en contexto de trombosis crónica. Vena yugular interna derecha de calibre conservado, permeable. Algunas tenues áreas de relleno alveolar en segmento apical del lóbulo superior derecho. Nódulos pulmonares bilaterales, los de mayor tamaño ubicados en el segmento apical del lóbulo superior derecho, de 10 mm (imagen 82) y en el segmento ápico posterior de lóbulo superior izquierdo de 6 mm (imagen 71). Banda atelectásica en la língula. Mínimo derrame pleural derecho. Adenopatías mediastínicas paratraqueales izquierdas de hasta 13 mm. Corazón de tamaño normal. Leve derrame pericárdico. Resto de los grandes vasos mediastínicos de calibre y trayecto conservado. Placas de ateroma en aorta torácica, vasos supraaórticos y arterias coronarias. Marcapasos en región pectoral izquierda con electrodos con extremos distales en aurícula y VD. Hernias diafragmáticas posteriores bilaterales, con contenido adiposo, no complicadas. No identifico lesiones óseas de aspecto agresivo.

Impresión:
Masa pulmonar de aspecto neoplásico paratraqueal e hiliar derecha, que invade la vena cava superior asociado a adenopatías mediastínicas y nódulos pulmonares bilaterales. Mínimo derrame pleural derecho y pericárdico. Enfisema centro acinar. Signos de trombosis venosa crónica de la vena yugular interna izquierda. Hernias diafragmáticas bilaterales, no complicadas. Ateromatosis aórtica, de vasos supraaórticos y arterias coronarias.